HALLAZGOS: Árbol traqueo -bronquial principal permeable. No se identifican imágenes de condensación. Numerosas pequeñas opacidades nodulares bilaterales en vidrio esmerilado de entre 3 y 6 mm, los de mayor tamaño en lóbulo superior izquierdo (imagen 79) y lóbulo inferior izquierdo (imágenes 134, 192, 214) . Pequeños nódulos sólidos de 2 mm en lóbulo superior derecho (imagen 72 y 86). Leve enfisema centroacinar y mínimo paraseptal bilateral, mayor en lóbulos superiores. Corazón de tamaño normal. Pericardio fino, sin derrame. Discreto realce de la pleura basal derecha y derrame laminar ipsilateral. Grandes vasos mediastínicos de de calibre trayecto conservados. Placas parietales ateromatosas calcificadas en el arco. No identifico linfonodos mediastínicos mayores de 10 mm. Esqueleto torácico sin lesiones agresivas evidentes.
IMPRESIÓN: Pequeños nódulos sólidos y subsólidos de naturaleza indeterminada. Leve enfisema pulmonar. Ateromatosis aórtica. Discreto realce pleural y mínimo derrame derecho.